INFORME DE TC DE TÓRAX
HALLAZGOS: Tráquea y árbol bronquial principal permeable de calibre conservado. Vasos mediastínicos de configuración habitual, así como los vasos supraaórticos. No identifico linfonodos mediastínicos mayores de 10 mm. Se observan dos vías venosas centrales, cuyos extremos se ubican en vena cava superior y en tronco braquio cefálico izquierdo. Sonda enteral ocupando el lumen esofágico., avanzada hasta abdomen (su extremo distal no es visible). Corazón aumentado de volumen sin signos de derrame pericárdico. Cambios pulmonares
IMPRESIÓN DIAGNÓSTICA: No se identifica neumotórax. IR: Condensaciones pulmonares bibasales asociada a derrame pleural bilateral, probablemente secundario a focos neumónicos. Leve cardiomegalia.